Informe de TC de tórax
Hallazgos: Árbol tráqueo bronquial principal permeable. Pulmones adecuadamente insuflados. No se observa foco de condensación. Nódulos bilaterales de hasta 5 mm, sin cambios respecto a estudio previo. Superficies pleurales y pericardio sin alteraciones. Corazón de tamaño normal. Ha remitido la dilatación ventricular derecha observada en estudio previo. Grandes vasos mediastínicos de calibre y trayecto normales. Tronco de la arteria pulmonar mide 20 mm. Ya no se observa defecto de llene en arteria para el segmento basal posterior derecho. Arteria carótida común izquierda se origina de tronco braquiocefálico, variante anatómica. Linfonodo retrotraqueal descrito de 10 mm en examen previo ha disminuido de tamaño, ahora mide 7 mm. No se observa otros linfonodos mediastínicos aumentados de tamaño ni colecciones mediastínicas. Clips metálicos en esófago distal. Esqueleto torácico sin lesiones líticas ni infiltrativas evidentes. Secuela de fractura clavicular derecha.
Impresión: Remisión del tromboembolismo pulmonar y de la dilatación ventricular derecha. Nódulos pulmonares de naturaleza indeterminada. Resto sin cambios.